INFORME DE TC DE TÓRAX

ANTECEDENTES CLÍNICOS:
Nódulo pulmonar, estudio.

HALLAZGOS:
Tráquea y bronquios principales permeables. Alteración de arquitectura pulmonar caracterizada por áreas de retracción, atelectasia cicatricial parcial del lóbulo superior izquierdo, y bronquiectasias. Múltiples nódulos pulmonares calcificados, de aspecto residual en ambos campos pulmonares, de mayor tamaño se observa en el tercio medio campo derecho mide aproximadamente 10 mm. La densidad parénquima pulmonar se observa marcadamente heterogénea con extensas áreas de disminución de densidad, que se exacerba al adquirir en espiración, consistente con un patrón de bronquiolitis obliterativa. Linfoadenopatías subcarinales y en hilio pulmonar izquierdo. Aorta y arteria pulmonar de calibre normales. No se observa derrame pleural ni derrame pericárdico.

IMPRESIÓN:
Múltiples granulomas calcificados pulmonares. Atelectasia cicatricial parcial del lóbulo superior izquierdo. Alteración de la vía aérea con patrón de bronquiolitis obliterativa.